Hallazgos:
Vía aérea permeable. No se han agregado focos de condensación. Gruesa banda atelectásica en el lóbulo inferior izquierdo. Persiste el derrame pleural derecho leve y atelectasia pasiva de similar cuantía que en estudio anterior. Grandes vasos y corazón sin cambios. Disminución de grosor miocárdico de pared lateral. No se observan adenopatías mediastínicas o hiliares. Fractura esternal. Ha disminuido el tamaño de la colección hemática. Resto del estudio sin variaciones.